Hallazgos:
Examen técnicamente adecuado, con buena opacificación de la arteria pulmonar y sus ramas, aunque con artefacto de movimiento. No se observan defectos de llene en el árbol arterial pulmonar compatibles con trombos. Tronco de la arteria pulmonar de 25 mm de diámetro. Cámaras cardiacas de tamaño conservado, con relación VD/VI < 1. Grandes vasos mediastínicos sin alteraciones. No se observan linfonodos mediastínicos aumentados de tamaño. Leve derrame pleural bilateral. Pericardio sin alteraciones. Árbol traqueo-bronquial principal permeable. Pulmones hipoinsuflados. Condensaciones bilaterales, con aspecto de atelectasias bibasales. Tenues opacidades en vidrio esmerilado en ambos lóbulos superiores que podrían ser secundarias a hipoinsuflación. No se observan nódulos pulmonares mayores de 5 mm de diámetro. Esqueleto torácico con cambios degenerativos, sin lesiones traumáticas ni destructivas. Se identificaba sonda cursando con esófago. En la porción visible del abdomen destaca colección líquida periesplénica, presente estudio previo y que en sus porciones visibles impresionan sin cambios.

Impresión diagnóstica:
Examen sin evidencias de tromboembolismo pulmonar. Leve derrame pleural bilateral.